Informe de TC de tórax

Hallazgos:
Árbol tráqueo bronquial principal permeable. Signos enfermedad pulmonar intersticial caracterizado por retículo subpleural y bronquiectasias por tracción de predominio en los lóbulos inferiores. No se observan escasas imágenes de panalización, particularmente en el lado izquierdo. No se identifican focos de condensación, micronódulos o signos de atrapamiento aéreo. Pequeños granulomas calcificados. No se observan focos de condensación. Superficies pleurales y pericardicas sin alteraciones. Corazón con prominencia de las cavidades derechas. Placas calcificadas aorto coronarias y de vasos supraaórticos. Ectasia de la aorta ascendente, mide hasta 40 mm. El tronco de la arteria pulmonar mide hasta 30 mm. Defecto de llene hipodenso en el segmento anterior del lóbulo superior derecho compatible con un trombo. Dilatación de arterias bronquiales de hasta 3 mm. No se observan linfonodos mediastínicos aumentados de tamaño. Esqueleto torácico sin lesiones traumáticas ni destructivas evidentes. Cambios degenerativos de la columna a nivel torácico.

Impresión:
Enfermedad intersticial pulmonar difusa, con patrón de posible UIP. Signos de tromboembolismo pulmonar, posiblemente residual de su TEP de Diciembre. Hallazgos sugerentes de hipertensión pulmonar. Dilatación leve de arterias bronquiales. Ectasia de la aorta ascendente.